Tomografía computada de tórax
Hallazgos: Árbol tráqueo-bronquial principal permeable. Grandes vasos mediastínicos de trayecto y calibre normales, con placas de ateroma calcificadas aórticas y en troncos supraaórticos. Enfisema centrolobulillar en lóbulos superiores. Nódulo sólido de 13 mm en segmento apicoposterior del lóbulo superior izquierdo , sin cambios respecto a tomografía de febrero. Desaparición del nódulo supleural de 8 mm descrito en el segmento apico posterior del lobulo superior izquierdo en examen previo. Masa sólida de 25 x 32 mm, de contornos lobulados, que se extiende al pulmón izquierdo, y engloba las estructuras vasculares adyacentes, las que se encuentran permeables (media 40 x 39 mm). No se observa derrame pleural. Disminución de tamaño de adenopatia paratraqueal inferior izquierda. Mide 8 mm (media 16 mm). Corazón de tamaño normal. Nódulo mamario izquierdo parcialmente calcificado de 7 mm, sin cambios.
Impresión: Nódulos sólidos pulmonares izquierdos de similar tamaño que en exámen previo.. Disminución de tamaño de la masa mediastínica izquierda y de la adenopatía paratraqueal inferior izquierda. Ateromatosis cálcica de aorta y troncos supraaórticos.